Informe de TC de tórax

Descripción de hallazgos:
Examen técnicamente adecuado, con buena opacificación de la arteria pulmonar y sus ramas. No se observan defectos de llene en el árbol arterial pulmonar compatibles con trombos. Tronco de la arteria pulmonar de 43 mm de diámetro. Aumento del diámetro de las arterias pulmonares bilateralmente. Ventrículo derecho de mayor diámetro que el izquierdo. Aurícula derecha aumentada de tamaño. Leve derrame pericárdico. Grandes vasos mediastínicos sin alteraciones. No se observan linfonodos mediastínicos aumentados de tamaño. Árbol traqueo-bronquial principal permeable. Pulmones adecuadamente insuflados, sin imágenes de condensación ni nódulos. No se observa derrame pleural. Reflujo del contraste desde vena cava inferior hacia venas suprahepáticas. Marcapasos bicameral con electrodos en ventrículo y aurícula derechos. Esqueleto torácico sin lesiones.

Impresión:
Examen sin evidencias de tromboembolismo pulmonar. Signos de hipertensión pulmonar, asociados a aumento de tamaño de las cavidades derechas. Regurgitación del contraste hacia la vena cava inferior y venas suprahepáticas que puede estar en contexto de insuficiencia tricuspídea. Leve derrame pericárdico.